Tomografía computada de tórax
Hallazgos: Examen técnicamente adecuado, con buena opacificación de la arteria pulmonar y sus ramas. No se observan defectos de llene en el árbol arterial pulmonar compatibles con trombos. Tronco de la arteria pulmonar de 25 mm de diámetro. Cámaras cardiacas de tamaño conservado, con relación VD/VI < 1. Extensas calcificaciones en vasos coronarios. Grandes vasos mediastínicos de calibre conservado. Numerosas placas hipodensas parcialmente calcificadas en aorta torácica de predominio en arco y porción descendente. Los vasos supraaórticos también presentan placas hipodensas parcialmente calcificadas. Adenopatías mediastínicas prevasculares, epipericárdica y paratraqueales superiores e inferiores derechas de hasta 11 mm. Adenopatía subcarinal derecha de 17 mm. Linfonodos hiliares bilaterales de hasta 10 mm. También se observa la presencia de linfonodos supraclaviculares bilaterales, menores de 10 mm pero de morfología redondeada. Leve derrame pleural bilateral, de mayor cuantía a izquierda. Moderado a severo derrame pericárdico que alcanza un espesor máximo de hasta 19 mm. Árbol traqueo-bronquial principal permeable. Bronquiectasias de aspecto varicoso en lóbulo superior derecho. Enfisema centrolobulillar y paraseptal de predominio lóbulos superiores. Bula apical derecha de 16 x 38 mm. No se observan imágenes de condensación. Se identifican algunas opacidades nodulares irregulares, en lóbulos superiores y lóbulo medio, con tenue vidrio esmerilado periférico. Opacidad nodular apical derecha, con calcificación central, posiblemente cicatricial. Nódulos calcificados bilaterales, benignos. Atelectásicas bibasales. Esqueleto torácico sin lesiones infiltrativas evidentes. Numerosas lesiones hipodensas hepáticas, con densidad cercana al agua, con el aspecto de quistes.
Impresión: Examen sin evidencias de tromboembolismo pulmonar. Moderado a severo derrame pericárdico. Opacidades nodulares irregulares con tenue vidrio esmerilado periférico, posiblemente de origen inflamatorio - Infeccioso. Enfisema pulmonar. Adenopatías mediastínicas de aspecto indeterminado. Leve derrame pleural bilateral. Ateromatosis aortocoronaria y de vasos supraaórticos